Hallazgos: Tráquea y bronquios principales permeables. Tubo endotraqueal con extremo aproximadamente a 35 mm de la carina. Focos de condensación atelectásicos de ambos lóbulos inferiores. Moderado derrame pleural bilateral, que no ha variado significativamente respecto a examen previo. Grandes vasos mediastínicos de trayecto y calibre conservados. Corazón de tamaño normal. Calcificaciones en arterias coronarias. Cambios post quirúrgicos de interposición de asa enteral en mediastino anterior. Leve aumento de densidad del tejido adiposo circundante al asa interpuesta. En el mediastino superior izquierdo, en relación a trayecto de esofagostomía antigua se identifica una imagen lineal con contenido líquido-aérea bien delimitada, que mide aproximadamente 47 x 11 mm. No se observan linfonodos mediastínicos mayores de 10 mm. Catéter venoso yugular derecho con extremo insinuado en aurícula derecha. Suturas metálicas en piel en línea media de la pared abdominal anterior.
Impresión: Focos de condensación atelectásicos bibasales asociados a moderado derrame pleural sin cambios significativos. Cambios quirurgicos en el mediastino superior izquierdo Ateromatosis cálcica de arterias coronarias.